Informe de TC de tórax

Hallazgos:
En ambos pulmones se observan focos de condensación de morfología nodular de distribución peribronquial, la mayor de ellas de 13 mm. que se distribuye principalmente en las regiones superiores. Algunos de estos nódulos presentan pequeñas imágenes aéreas en su interior con aspecto de broncograma. En ambos lóbulos inferiores se observa focos de condensación, mayor a izquierda, en el lóbulo inferior derecho se asociado a aumento de densidad en vidrio esmerilado y algunas opacidades nodulares paqueñas. Discreto derrame pleural izquierdo. Grandes vasos de configuración y calibre conservado. Vía venosa con extremo e insinuado en aurícula. Corazón de tamaño normal. No se observa linfonodos hiliares o mediastínicos aumentados de tamaño.

Impresión diagnóstica:
Hallazgos compatibles con Aspergilosis invasiva. Discreto derrame pleural izquierdo.